Hallazgos:
Árbol traqueobronquial principal permeable. Opacidades pleuropulmonares en segmentos anterior del lóbulo superior derecho y lateral del lóbulo medio asociado a bronquiolectasias por tracción. Nódulos pulmonares bilaterales, de distintos tamaños, la mayoría periféricos y subpleurales, el de mayor tamaño en el lóbulo inferior derecho en el segmento basal superior, de 10 mm. Fino retículo subpleural bilateral mayor en las bases. No se observa derrame pericárdico ni derrame pleural. Corazón de tamaño normal. Calcificaciones coronarias. Grandes vasos mediastínicos de trayecto y calibre normales. Ateromatosis aórtica y de vasos supraaórticos. Linfonodos mediastínicos menores de 10 mm. Leve engrosamiento peribronquial de aspecto residual en el lóbulo medio. Fracturas antiguas de arcos costales posteriores 8°, 9° y 10° costilla derecha. Pequeños nódulos hipodensos tiroideos derechos.

Impresión:
Nódulos pulmonares bilaterales, que pudieran corresponder a implantes secundarios. Opacidades pleuropulmonares derechas de aspecto post actínico. Ateromatosis aortocoronaria y de vasos supraaórticos.